TC de tórax

Hallazgos:
El pequeño nódulo pulmonar de 3 mm en el segmento anterior del lóbulo superior y el nódulo subpleural de 2 mm del pulmón derecho no presentan variaciones. Ya no se observan los nódulos del segmento anterior del lóbulo superior izquierdo. No han aparecido otros nódulos. No se observan focos de condensación ni signos de enfermedad intersticial. Grandes vasos de configuración y calibre conservado. Timo de morfología normal, sin cambios de tamaño. No se observan linfonodos mediastínicos, hiliares o parietales aumentados de tamaño. Linfonodos axilares normales.

Impresión:
Nódulos pulmonares derechos sin cambios al comparar con estudio previo. Los nódulos pulmonares izquierdos actualmente no se observan.